Tomografía computada de tórax

Hallazgos:
Árbol traqueobronquial principal permeable. Pulmones adecuadamente insuflados, sin imágenes de condensación ni nódulos mayores de 3 mm. Escasas imágenes de enfisema centrolobulillar y paraseptal bilateral. Tenues densidades centrolobulillares en ambos pulmones, más acentuados en lóbulos superiores Superficies pleurales y pericardio sin alteraciones. Corazón de tamaño normal. Grandes vasos mediastínicos de trayecto y calibre normales. No se observan linfonodos mediastínicos aumentados de tamaño. Esqueleto torácico sin alteraciones. Imagen nodular exofítica hipodensa en el riñón izquierdo que mide 12 mm en su diámetro mayor, posiblemente quística.

Impresión:
Enfisema pulmonar leve. Bronquiolitis respiratoria del fumador.